Tomografía computada de tórax
Hallazgos: Vía aérea principal permeable. No se identifica imágenes de condensación. Nódulo sólido en el segmento superior del lóbulo inferior izquierdo de 4 mm. Existe otro nódulo pulmonar sólido en el segmento basal lateral del lóbulo inferior izquierdo de 3 mm y otro nódulo sólido en el segmento basal antero- medial del lóbulo inferior izquierdo de 5 mm. Grandes vasos mediastínicos de calibre y trayecto conservados. Corazón de tamaño normal. Pleura y pericardio sin alteraciones. Linfonodos mediastínicos de tamaño normal. No se observa lesiones óseas traumáticas ni destructivas en estas proyecciones.
Impresión diagnóstica: Nódulos pulmonares izquierdos de naturaleza indeterminada.